Informe de TC de tórax
Hallazgos: Vía aérea principal permeable. No se observa focos de condensación ni nódulos pulmonares. Linfonodo paracisural mayor derecho. No se observa derrame pleural. Grandes vasos mediastínicos de calibre normal. Corazón de tamaño normal. No se observa derrame pericárdico. No se identifican adenopatías ni lesiones óseas. Escaso tejido tímico en mediastino anterior, posiblemente por hiperplasia.
Impresión: Sin evidencias de diseminación torácica.